Tomografía computada de tórax
Descripción de hallazgos: Árbol tráqueo-bronquial principal permeable. Desde la pared anterior de la tráquea distal hasta el bronquio intermedio se observa imagen lineal hiperdensa que puede corresponder a mucosidad. No se observan focos de condensación. Nódulo sólido de 5 mm en el segmento lateral del lóbulo inferior izquierdo (imagen 87), nódulos bilaterales menores a 3 mm calcificados. Superficies pleurales y pericardio sin alteraciones. Corazón de tamaño normal. Grandes vasos mediastínicos de trayecto y calibre normales. No se observan linfonodos mediastínicos ni hiliares mayores a 10 mm. Esqueleto torácico sin lesiones destructivas, espondilosis dorsal.
Impresión diagnóstica: Pequeños nódulos pulmonares de naturaleza indeterminada.